INFORME DE TC DE TÓRAX

HALLAZGOS:
Árbol traqueo-bronquial principal permeable. Discreto engrosamiento difuso de las paredes bronquiales asociado a calcificaciones en sus paredes. Quiste aéreo paratraqueal derecho, que puede corresponder a un divertículo traqueal. No se observan imágenes de condensación. Nódulo sólido en el segmento apical del lóbulo superior derecho de 6 mm (Imagen 87). Finas bandas atelectásicas en el lóbulo medio. No se observa derrame pleural. Pericardio sin alteraciones. Corazón de tamaño normal. Grandes vasos mediastínicos de trayecto y calibre normales. El tronco de la arteria pulmonar mide 30 mm. Múltiples pequeños linfonodos mediastínicos menores a 10 mm. Adenopatía paratraqueal baja de 10 mm. Cambios degenerativos de la columna dorsolumbar. Glándula tiroides aumentada tamaño en forma difusa.

IMPRESIÓN DIAGNÓSTICA:
Nódulo sólido apical derecho. Adenopatía paratraqueal baja. Finas bandas atelectásicas del lóbulo medio. Engrosamiento difuso y discreta calcificación de las paredes bronquiales. Aumento de tamaño de la glándula tiroides. Imagen sugerente de divertículo traqueal derecho.